Antecedentes clínicos:
Obs neumonía aspirativa. Obs tromboembolismo pulmonar. HD. Ligadura de varices esofágicas.

Descripción de hallazgos:
Tráquea y bronquios permeables, de calibre conservado. Moderado derrame pleural bilateral levemente mayor derecha con densidad en rango líquido, sin signos de tabicación o engrosamiento pleural. Atelectasia de los lóbulos inferiores asociado al derrame. Focos de condensación en las regiones posteriores, que es asocian a opacidades en vidrio esmerilado y condensación de preferencia peribronquiales en las regiones superiores. Aorta torácica y arteria pulmonar de calibre conservado. No se observan defectos de llene en el territorio vascular pulmonar que sugieran trombos. Corazón de tamaño normal. No se observan adenopatías mediastínicas o hiliares. Engrosamiento de la pared esofágica. Vía venosa con extremo en vena cava superior. Estructura ósea sin lesiones destructivas o infiltrativas.

Impresión diagnóstica:
Sin hallazgos sugerentes tromboembolismo pulmonar. Moderado derrame pleural bilateral. Focos de condensación pulmonar bilaterales, que plantean el diagnóstico diferencial de aspiración - compromiso infeccioso y menos probablemente un edema pulmonar.